Informe de TC de tórax

Descripción de hallazgos:
Vía aérea principal permeable. Leve engrosamiento bronquial difuso bilateral. Enfisema paraseptal y centrolobulillar bilateral, con distribución predominante en ambos lóbulos superiores. Opacidades reticulares subpleurales derechas, de predominio en los segmentos basales y superior del lóbulo inferior del mismo lado, con algunas bronquiolectasias por tracción. No se observa panal. No se identifica focos de condensación ni nódulos pulmonares sospechosos. No hay evidencia derrame pleural. Corazón de tamaño normal. Ateromatosis coronaria calcificada. Escasa cantidad de líquido pericárdico. Grandes vasos mediastínicos de calibre conservado. Ateromatosis calcificada aórtica y de vasos supraaórticos. Linfonodos mediastínicos de tamaño conservado. Esqueleto torácico sin lesiones óseas de aspecto agresivo. Reservorio de quimioterapia en región pectoral derecha con extremo distal del catéter en vena braquiocefálica, la cual se observa disminuida de calibre con signos sugerentes de trombosis crónica. Esteatosis hepática difusa.

Impresión diagnóstica:
Enfermedad pulmonar intersticial con elementos de fibrosis, inconsistente con UIP. Enfisema centrolobulillar y paraseptal bilateral, de predominio en ambos lóbulos superiores. Ateromatosis calcificada aortocoronaria y de vasos supraaórticos. Esteatosis hepática difusa.